TC DE TÓRAX
HALLAZGOS: Árbol tráqueo-bronquial principal permeable. Pulmones sin imágenes de condensación. Nódulos pulmonares bilaterales menores de 4 mm, estables en número y tamaño con respecto a estudio previo. No se observan nuevos nódulos. Superficies pleurales y pericardio sin alteraciones. Corazón de tamaño normal. Grandes vasos mediastínicos de trayecto y calibre normal. No se observan linfonodos mediastínicos aumentados de tamaño. Esqueleto torácico sin lesiones traumáticas ni infiltrativas evidentes. En el segmento II del hígado se observa una lesión focal hipodensa de 8 mm de diámetro mayor, sin cambios, En el tercio superior del riñón derecho se observa un quiste de aspecto simple de 30 mm de diámetro mayor, también sin cambios.
IMPRESIÓN: Control de pequeños nódulos pulmonares bilaterales, estables en número y tamaño con respecto a estudio previo.